Tomografía computada de tórax
Descripción de hallazgos: Árbol tráqueo-bronquial principal permeable. Grandes vasos mediastínicos de trayecto y calibre normal. Pulmones bien insuflados, sin imágenes de condensación. Atelectasia subsegmentaria en el segmento lingular inferior. Atelectasia lineal basal izquierda. No se observan nódulos mayores de 3 mm. No se observa derrame pleural. Linfonodos mediastínicos y axilares levemente aumentados de tamaño. Corazón de tamaño normal. En abdomen visible se observa pequeño nódulo de 8 mm ubicado en suprarrenal izquierda y un quiste de 8 mm en riñón izquierdo.
Impresión: Atelectasias subsegmentarias izquierdas. Linfonodos mediastínicos y axilares levemente aumentados de tamaño. Pequeño nódulo suprarrenal izquierdo. Quiste renal izquierdo.